TC de tórax
Hallazgos: Árbol traqueo-bronquial principal permeable. Áreas de engrosamiento de las paredes bronquiales asociado a tenue vidrio esmerilado peribronquial bilateral, no evidentes en estudio previo. No se observa focos de condensación ni nódulos sospechosos. Atelectasias subsegmentarias en el lóbulo inferior izquierdo. Ha disminuido el derrame pleural, persiste leve derrame pleural izquierdo. Corazón de tamaño normal. No se observa derrame pericárdico. Grandes vasos mediastínicos de trayecto y calibre normales. Reservorio de quimioterapia en región pectoral izquierda con extremo distal en vena cava superior. No se observa ganglios mediastínicos aumentados de tamaño. No se observan lesiones óseas infiltrativas. Fracturas antiguas en 2º, 3° y 4° arcos costales anteriores derechos.
Impresión diagnóstica: Leve derrame pleural izquierdo. Signos inflamatorios de la vía aérea.